Descripción de hallazgos: Árbol traqueo bronquial principal permeable. Parénquima pulmonar de estructura normal, sin focos de condensación. Atelectasia parcial del lóbulo medio. Persiste nódulo pulmonar calcificado en segmento superior de LII, sin cambios con examen previo. Superficies pleurales sin alteraciones. No se observa derrame pleural. Grandes vasos mediastínicos de tamaño normal. El tronco de la arteria pulmonar mide 29 mm. Calcificaciones parietales aorticas. Corazón de tamaño normal. Pericardio sin alteraciones. No se observan adenopatías hiliares bilaterales, persisten las subcarinales, axilares y paratraqueales pero de menor diámetro, comparado con examen previo.
Impresión: Adenopatías subcarinales axilares y paratraqueales de menor tamaño en comparación con examen previo. Ateromatosis calcica aórtica.